Informe de TC de tórax

Hallazgos:
Tráquea y bronquios principales de calibre normal, permeables con discreto engrosamiento difuso de las paredes. Mosaico de perfusión difuso pulmonar bilateral, con menor número de estructuras vasculares en las áreas hipodensas, que se acentúa en adquisiciones en espiración, compatible con atrapamiento aéreo. Nódulo de 3 mm en el segmento apical del lóbulo superior derecho (imagen 68). Bandas atelectásicas en segmentos anteriores de los lóbulos superiores. No se observa condensaciones ni derrame pleural. Corazón de tamaño normal. Arteria pulmonar de calibre normal. Aorta de calibre y trayecto normales. No se identifica adenopatías mediastínicas ni axilares. No se identifica lesiones óseas de carácter destructivo. Pequeña hernia hiatal por deslizamiento. Diminución difusa del coeficiente de atenuación hepático.

Impresión:
Hallazgos sugerentes de bronquiolitis constrictiva. Pequeño nódulo pulmonar del lóbulo superior derecho de naturaleza indeterminada. Pequeña hernia hiatal. Esteatosis hepática difusa.